Tomografía computada de tórax

Descripción de hallazgos:
Cáncer de endometrio, no se cuenta con exámenes previos. Hallazgos. Tráquea y bronquios principales permeables, con engrosamiento parietal difuso, especialmente en el pulmón izquierdo. Bandas parenquimatosas retráctiles asociadas a calcificaciones y bronquiolectasias por tracción en el segmento apicoposterior de lóbulo superior izquierdo, de aspecto secuelar tuberculoso. Otra banda más pequeña similar en la língula. Nódulo calcificado en el lóbulo superior izquierdo, benigno. No se observa focos de condensación. Nódulo sólido de 5 mm en el segmento basal lateral del lóbulo inferior izquierdo (imagen 235). Disminución difusa de la densidad del parénquima del pulmón izquierdo, con menor calibre de las estructuras vasculares, también hay un patrón de atenuación en mosaico con similares características en las áreas hipodensas en el pulmón derecho. Tenues densidades centrolobulillares micronodulares en lóbulos superior e inferior derechos. No se observa derrame pleural. Grandes vasos mediastínicos de calibre conservado. Calcificaciones parietales aórticas y en troncos supraaórticos. Corazón de tamaño normal, no se observa derrame pericárdico. No se observa adenopatías. Linfonodos calcificados mediastínicos e hiliares derechos. Pequeña hernia hiatal por deslizamiento. Esqueleto torácico sin lesiones de aspecto agresivo.

Impresión:
Pequeño nódulo pulmonar basal izquierdo de naturaleza indeterminada. Signos de bronquiolitis constrictiva bilateral, mayor a izquierda. Densidades micronodulares centrolobulillares en el pulmón derecho, que pueden ser de origen inflamatorio de la vía pequeña. Ateromatosis aórtica. Hernia hiatal.